TC de tórax

Descripción de hallazgos:
El examen demuestra válvula aórtica de morfología tricúspide, con engrosamiento y calcificación severa de los velos. El anillo valvular tiene diámetros aproximados de : 22.9 x 26.7 mm. La aorta ascendente a nivel de los senos de Valsalva mide 42 mm. En la unión sino tubular 33 mm. La aorta ascendente presenta un diámetro máximo de 43 mm., presentando mínima calcificación. Distancia entre el anillo y la arteria coronaria izquierda a 12 mm., arteria coronaria derecha 16 mm. Proyección estimada como óptima: oblicua anterior izquierda 10°, caudal 22°. El arco aórtico tiene ramificación convencional, moderada calcificación, sin evidencias de hematoma ni disección. Troncos supraaórticos de calibre normal. Ambas arterias subclavias permeables. Marcada tortuosidad de las subclavias. Aorta descendente torácica de calibre en límites normales. Con respecto a la aorta abdominal esta es tortuosa presentando moderada calcificación sin evidencias de dilatación aneurismática ni estenosis. Eje ilio femoral derecho tortuosidad : moderada. Calcificación : moderada. Diámetro mínimo segmento ilíaco común : 9 mm. Ilíaca externa : 8 mm. Femoral común: 7 mm. Eje ilio femoral izquierdo: tortuosidad : severa. Calcificación : moderada. Diámetro mínimo. Ilíaca común : 8 mm. Ilíaca externa: 6 mm. Femoral común: 7 mm. Segmento valorable de las femorales superficiales permeables. Las ramas principales de la aorta abdominal se observan permeables, con calcificaciones. Secuelas parenquimatosas adelgazadas en la mitad inferior del riñón derecho. Pulmones insuflados, de volumen levemente aumentado con evidencias de moderado enfisema y leve fibrosis cortical en los lóbulos inferiores. Nódulo subpleural de 8 mm. basal lateral del lóbulo derecho.

Impresión diagnóstica:
Control de ateromatosis y estenosis severa calcificada de la válvula aórtica. Proyección estimada como óptima: oblicua anterior izquierda 10°, caudal 22°. Dilatación de la aorta ascendente. Moderado enfisema, leve fibrosis pulmonar, nódulo pulmonar del lóbulo inferior derecho de aspecto indeterminado. Secuelas parenquimatosas del riñón derecho. Saluda a